TC DE TÓRAX
HALLAZGOS: Tráquea y bronquios principales permeables, irregularidad y engrosamiento parietal de bronquios fuentes, con algunas secreciones en el lumen. Signos de lobectomía superior izquierda. Enfisema pulmonar paraseptal sustancial y centrolobulillar moderado. No se observa focos de condensación. Algunas opacidades en vidrio esmerilado en el lóbulo superior derecho, que no han variado. Pequeñas densidades subpleurales apicales izquierdas, de aspecto residual. No se observa derrame pleural. Grandes vasos mediastínicos permeables y de calibre normal. Placas de ateroma parietales aórticas calcificadas y no calcificadas, algunas de superficie irregular en la aorta descendente. Defectos de llenado centrales hipodensos en ramas segmentaria y subsegmentaria basal lateral del lóbulo inferior izquierdo. Corazón de tamaño aumentado a expensas de las aurículas. No se observa derrame pericárdico. Pequeña hernia hiatal por deslizamiento. Aumentado de tamaño de la glándula tiroides. No se observaron adenopatías. Sin lesiones óseas de carácter agresivo.
IMPRESIÓN DIAGNÓSTICA: Tromboembolismo pulmonar segmentario y subsegmentario basal izquierdo de aspecto agudo, sin signos de sobrecarga ventricular derecha. Enfisema pulmonar. Opacidades en vidrio esmerilado en lóbulos superior derecho, sin cambios. Sin nuevas opacidades pulmonares. Ateromatosis aórtica. Pequeña hernia hiatal. Bocio leve.